Descripción de hallazgos:
Vía aérea principal permeable. Leve dilatación bronquial en los lóbulos inferiores, principalmente a derecha. No se observa focos de condensación. Nódulos pulmonares sólidos subpleural de 9 mm y otro periférico de 6 mm en la língula . No se observa derrame pleural. Glándula tiroides heterogénea y con nódulos hipodensos bilaterales. Grandes vasos mediastínicos permeables y de calibre normal. Corazón de tamaño normal, no se observa derrame pericárdico. Linfonodos mediastínicos normales. Esqueleto torácico sin lesiones destructivas.

Impresión:
Nódulos pulmonares en la língula, de naturaleza indeterminada. Bronquiectasias cilíndricas aisladas en los lóbulos inferiores. Bocio nodular.